HALLAZGOS: Vía aérea principal permeable. No se observa focos de condensación ni nódulos pulmonares sospechosos. Disminución de volumen de las bases pulmonares, con atelectasias en banda en el lóbulo medio, língula y segmentos basales de los lóbulos inferiores, que han disminuido discretamente respecto a examen previo y que persisten en adquisiciones en prono. Grandes vasos mediastínicos permeables y de calibre conservado. Corazón de tamaño normal. Leve derrame y engrosamiento pericárdico, que no ha variado significativamente, alcanza un espesor de 6 mm No se observaron adenopatías. Superficie pleural lisa, sin derrame. Sin lesiones óseas de carácter agresivo. Leve aumento difuso de tamaño de la glándula tiroides.
IMPRESIÓN: Atelectasias bibasales persistentes, que pueden estar en contexto de "pulmón encogido". Leve engrosamiento y derrame pericárdico. Bocio leve.